TC de tórax
Hallazgos: Árbol traqueo-bronquial principal permeable. Algunas secreciones traqueales. Atelectasia cicatricial con bronquiectasias en segmento superior del lóbulo inferior derecho. No se identifican focos de condensación ni nódulos sospechosos. Opacidades reticulares periféricas subpleurales bilaterales de extensión limitada y sin un claro predominio en su distribución. No se observa panalización. Superficies pleurales y pericardio sin alteraciones. Corazón de tamaño normal. Grandes vasos mediastínicos de trayecto y calibre conservados. Ateromatosis cálcica del arco aórtico y arterias coronarias. No se observan linfonodos mediastínicos aumentados de tamaño. Esqueleto torácico sin lesiones traumáticas ni infiltrativas evidentes.
Impresión: Estudio sin evidencia de diseminación torácica. Atelectasia cicatricial del segmento superior del lóbulo inferior derecho. Alteración pulmonar intersticial, de extensión limitada y sin caracteres de especificidad. Ateromatosis aortocoronaria.